Tomografía computada de tórax
Hallazgos: Árbol traqueo-bronquial principal permeable. Aumento de grosor de las paredes bronquiales e imágenes de impactación mucosa bronquial. Enfisema centrolobulillar destructivo avanzado y paraseptal , de distribución heterogénea, con bulas gigantes en el lóbulo superior izquierdo e inferior derecho. Pequeños nódulos sólidos de 3 y 4 mm en el segmento anterior de lóbulo superior derecho (imagen 119 y 158), nódulo subpleural de 7 mm en la língula (imagen 218). Atelectasias de aspecto cicatricial en el segmento basal lateral y posterior del LID y segmento lingular. No se observan imágenes de condensación. Superficies pleurales y pericardio sin alteraciones. Corazón de tamaño normal. Grandes vasos mediastínicos de trayecto y calibre normales. No se observan linfonodos mediastínicos aumentados de tamaño. Esqueleto torácico sin lesiones de aspecto agresivo. Lesión focal hepática hipodensa de 20 mm, probablemente quística.
Impresión: Enfisema pulmonar avanzado asociado a extensas bulas enfisematosas según lo descrito. Nódulos pulmonares, indeterminados.